Informe de TC de tórax

Hallazgos:
Examen técnicamente adecuado, con buena opacificación de la arteria pulmonar y sus ramas. No se observa defectos de llene en el árbol arterial pulmonar compatibles con trombos. Tronco de la arteria pulmonar de 26 mm de diámetro. Cámaras cardiacas de tamaño conservado, con relación VD/VI < 1. La arteria y vena mamaria interna derechas se encuentran aumentadas de calibre, permeables, sin áreas de estenosis. En su segmento craneal, dan origen a extensas colaterales dilatadas que se distribuyen por el tercio superior del hemitórax y la extremidad superior derecha. El tronco braquiocefálico derecho y la subclavia derecha se observan aumentadas de calibre, sin áreas de estenosis ni defectos de llene. Restantes grandes vasos mediastínicos permeables, de calibre normal. Calcificaciones parietales aorticas. No se observan linfonodos mediastínicos aumentados de tamaño. Superficies pleurales y pericardio sin alteraciones. Árbol traqueo-bronquial principal permeable. Sin imágenes de condensación ni nódulos sospechosos. Pequeño nódulo de 3 mm en el segmento apical del lóbulo superior derecho, inespecífico. Esqueleto torácico sin lesiones traumáticas ni infiltrativas evidentes. Aumento de la densidad del tejido adiposo de la raíz del mesenterio, con presencia de linfonodos aumentados de tamaño hasta 13 mm. En el espesor del músculo pectoral mayor izquierdo se observa un nódulo ovalado con densidad de tejido adiposo de aproximadamente 76 mm.

Impresión:
Extensas colaterales en el hemitórax superior y extremidad superior a derecha, según lo descrito. Ateromatosis aórtica. Signos de paniculitis mesentérica. Nódulo de estirpe lipomatosa pectoral izquierdo, posiblemente lipoma.